Informe de TC de tórax
Descripción de hallazgos: Arbol tráqueo bronquial permeable. Pequeños traqueoceles en la pared posterior de la traquea proximal y subcarinales, sin cambios. No se observan focos de condensación, en estas condiciones Disminución del volumen pulmonar. Patrón reticular axial intralobulillar y perisferico con engrosamiento septal interlobulillar y subpleural bilaterales. mayor a derecha, asociado a bronquioectasias-bronquiolectasias por tracción y panalización de predominio en los lóbulos inferiores, comprometiendo la superficie diafragmática. En general el patrón se mantiene estable, pero con discreto mayor reticulado y panal al comparar con los anteriores. No se observan nódulos mayores a 4 mm. No se observa derrame pleural. Corazón de tamaño normal, pericardio fino. Grandes vasos mediastínicos de trayecto normal. Dilatacion del tronco de la arteria pulmonar. Aorta ascendente mide 29 mm en el mismo eje. Linfonodos paratraqueales inferiores, subcarinales e hiliares bilaterales, aumentados de tamaño. sin cambios, el mayor de ellos paratraqueal inferior de hasta 12 mm Severa dilatación esofagica, sin cambios. Esqueleto toracico sin lesiones traumaticas ni infiltrativas evidentes.
Impresión: Fibrosis pulmonar difusa, con signos de leve progresión radiológica. Signos de hipertensión pulmonar. Dilatación esofágica, en contexto de su enfermedad de base, sin cambios.